Informe de TC de tórax

Descripción de hallazgos:
Árbol traqueo-bronquial principal permeable. Leve engrosamiento bronquial difuso. Pulmones con opacidades en vidrio esmerilado y pequeñas condensaciones parcheadas, bilaterales, subpleurales y de predominio en ambos lóbulos inferiores asociado a leve engrosamiento septal liso. Las que comprometen menos de 50% del parénquima pulmonar. No se identifican nódulos pulmonares mayores 5 mm de diámetro de aspecto sospechoso. No se identifica derrame pleural ni pericárdico. Corazón de tamaño normal. Leve ateromatosis aórtica - coronaria. Grandes vasos mediastínicos de trayecto y calibre normales. Tronco la arteria pulmonar de 24 mm de diámetro. No se observan linfonodos mediastínicos aumentados de tamaño. Esqueleto torácico cambios degenerativos, sin lesiones traumáticas ni destructivas.

Impresión:
Neumonía multifocal con patrón altamente sugerente de neumopatía por CoVID- 19 Ateromatosis aórtico coronaria.